Descripción de hallazgos: Vía aérea principal permeable. Ascenso de la cúpula frénica derecha. Atelectasia parcial del lóbulo inferior derecho y lóbulo medio. No se observa focos de condensación ni nódulos pulmonares de carácter sospechoso. Derrame pleural laminar derecho. Grandes vasos mediastínicos permeables y de calibre conservado. Corazón de tamaño normal, leve cantidad líquido pericárdico. Calcificaciones parietales aórticas y en troncos supraaórticos. Adenopatías cervical inferior izquierda de 22 mm y paracardíacas derechas agrupadas de hasta 14 mm de diámetro menor. Catéter yugular derecho con extremo distal en aurícula derecha. Sonda enteral avanzada a estómago. Sin lesiones óseas de carácter agresivo.
Impresión: Atelectasia parcial pulmonar derecha. Derrame pleural laminar derecho y leve derrame pericárdico. Adenopatías cervicales inferiores izquierdas y paracardíacas derechas.